Tomografía computada de tórax

ANTECEDENTES: obs TEP. Se logra adecuado contraste a nivel de arteria pulmonar y sus ramas segmentarias. No se identifican defectos de llenado endoluminales compatibles con trombos. Arteria pulmonar de calibre normal, mide hasta 25 mm de diámetro maximo. La relación ventrículo derecho - ventrículo izquierdo es menor a 1 y no se observa desviación del tabique interventricular hacia la izquierda. Aorta toráxica, troncos arteriales supra aórticos y arteria pulmonar, de calibre normales y permeables. Corazón de tamaño normal, sin derrame pericardico. Árbol tráqueo-bronquial principal de calibre normal y permeable. Pulmones bien insuflados, sin condensación. Nódulo calcificado de 6mm en segmento lateral del lóbulo medio, de naturaleza benigna. No hay derrame pleural ni neumotórax. No se observa linfonodos mediastínicos mayores a 10 mm.

Impresión:
Examen negativo para tromboembolismo pulmonar actual.